INFORME DE TC DE TÓRAX

HALLAZGOS:
Persiste el moderado derrame pericárdico de distribución circunferencial, asociado a engrosamiento pericárdico que no ha variado significativamente y que en adquisiciones tardías presenta áreas de realce. Tráquea y bronquios principales permeables. No se han agregado imágenes de condensación en parénquima pulmonar insuflado. Persiste el moderado derrame pleural izquierdo de densidad líquida, sin signos de loculación ni engrosamientos nodulares de la pleura. Se asocia atelectasia del lóbulo inferior izquierdo, el cual realza homogéneamente. Resolución significativa derrame pleural derecho y mejor expansión pulmonar lobar inferior. Corazón de tamaño conservado, calcificación en el plano valvular aórtico y del anillo mitral. Vena cava superior izquierda persistente, como variante. Dilatación del tronco de arteria pulmonar, alcanza de 37 mm. Algunas adenopatías paratraqueales derechas de hasta 12 mm, de similar tamaño. Catéter venoso central yugular derecho, con extremo distal insinuado en aurícula derecha.

IMPRESIÓN DIAGNÓSTICA:
Signos de pericarditis y moderado derrame pericárdico persistente. Moderado derrame pleural izquierdo asociado a atelectasia del lóbulo inferior. Resolución significativa del derrame pleural derecho. Signos de hipertensión pulmonar. Resto del estudio sin nuevos hallazgos.